Hallazgos: Tráquea y bronquios principales permeables. Engrosamiento bronquial bilateral. En ambos pulmones se observan nódulos centro lobulillares, muchos de ellos con morfología de árbol en brote y otros en vidrio esmerilado, en mayor número en el lóbulo inferior izquierdo donde se asocian a un foco de condensación periférico, prometen en segmento anterior y parte del segmento lateral. En este lóbulo se observan algunos nódulos periféricos en la condensación mejor definidos de hasta 4 mm. de diámetro. No se observa derrame pleural. Grandes vasos de configuración y calibre conservado. Corazón de tamaño normal. En el mediastino anterior se observa una lesión bilobulada de 3.5 x 2 cm. de diámetro con densidades diferentes en su interior. Los contornos de esta lesión son bien definidos y no presenta calcificaciones. Linfonodo paratraqueal superior derecho aumentado de tamaño, mide 15 mm. de diámetro. En los cortes abdominales visibles llama la atención un engrosamiento parietal asimétrico de la pared vesicular sospechoso de una lesión neoplásica.
Impresión: Foco de condensación en el lóbulo inferior izquierdo asociado a signos de bronquiolitis infecciosa. Lesión nodular mediastino anterior de aspecto no agresivo ¿teratoma?. Linfonodo mediastínico aumentado de tamaño. Engrosamiento asimétrico de la pared vesicular sospechoso de una lesión neoplásica.